TC de tórax

Hallazgos:
Examen con buena opacificación de la arteria pulmonar y sus ramas. Sin embargo presenta artefactos de movimiento, lo cual disminuye la sensibilidad del examen. No se observan defectos de llene en el árbol arterial pulmonar compatibles con trombos. Tronco de la arteria pulmonar de 30 mm de diámetro. Cámaras cardiacas con relación VD/VI < 1. Corazón de tamaño aumentado Grandes vasos mediastínicos sin alteraciones. Origen común del tronco arterial braquiocefálico y de la carótida interna común izquierda, como variante normal. Árbol traqueo-bronquial principal permeable. No se observan adenopatías mediastínicas No se identifica derrame pleural ni pericárdico Ateromatosis calcificada aórtica y troncos supraaórticos. Opacidades parcheadas bilaterales en vidrio esmerilado, en contexto de imágenes en espiración. En estas condiciones no se observan focos de condensación ni nódulos pulmonares sospechosos. Esqueleto torácico sin lesiones traumáticas ni destructivas evidentes.

Impresión:
Examen sin evidencias de tromboembolismo pulmonar. Cardiomegalia. Ateromatosis calcificada aórtica y troncos supraaórticos.